TC DE TÓRAX
DESCRIPCIÓN DE HALLAZGOS: Arbol tráqueo bronquial principal permeable. Masa sólida ovalada de aspecto neoplásico lingular inferior que mide 2.1 x 2.1 x 3.8 cm en los ejes coronal, AP y transversal, espiculada, de estructura heterogénea con uso de contraste, que se asocia a atelectasia del segmento y se relaciona con el bronquio principal, pero sin evidente invasión. Nódulos calcificados bilaterales. Derrame pleural de moderada cuantía mayor a derecha, con signos de tabicación. Corazón de tamaño aumento de tamaño. No se observa derrame pericárdico. Grandes vasos mediastínicos de trayecto y calibre conservado. Ulcera en el cayado aórtico con un pequeño trombo adherido de 9 mm. La aorta ascendente mide 34 mm., descendente 19 mm. y el tronco de la arteria pulmonar 32 mm. Se observa algunas calcificaciones parietales de la aorta y arterias coronarias. Linfonodo subcarinal calcificados de tamaño normal. Esqueleto óseo con alteraciones degenerativas
IMPRESIÓN DIAGNÓSTICA: Masa en segmento lingular inferior de aspecto neoplásico Derrame pleural bilateral tabicado de moderada cuantía Leve dilatación del tronco de la arteria pulmonar. Ateromatosis aórtica y vasos coronarios. Ulcera con trombo adherido en el cayado aórtico.